Descripción de hallazgos: Vía aérea principal permeable. No se observa focos de condensación ni nódulos pulmonares sospechosos. No se observa derrame pleural. Grandes vasos mediastínicos permeables y de calibre conservado. Corazón de tamaño normal. No se observa derrame pericárdico. No se identifica adenopatías. No se observa lesiones óseas traumáticas o infiltrativas. Pequeño nódulo hipodenso tiroideo derecho. Escaso tejido tímico en mediastino anterior, posiblemente por hiperplasia.
Impresión diagnóstica: Sin evidencias de diseminación secundaria.